TC DE TÓRAX

HALLAZGOS:
Aorta torácica de calibre y trayecto conservados en todos sus segmentos. Troncos supraaórticos permeables y de calibre normal. No se observa signos de sangrado activo. Tronco de la arteria pulmonar permeable y de calibre normal, así como sus ramas principales, sin trombos. Corazón de tamaño conservado. Dos catéteres centrales vía yugular interna derecha, con extremos en aurícula derecha. Linfonodos mediastínicos de tamaño normal. Superficies pleurales y pericardio sin alteraciones. Tráquea permeable, con algunas secreciones. Ocupación por contenido hipodenso del bronquio inferior derecho, que determina atelectasia casi completa del LID. Atelectasias subsegmentarias de LII. No se observa imágenes de condensación ni nódulos sospechosos. Persiste imagen quística intracisural, sin cambios respecto a estudio previo. Marcado aumento de volumen nodular de la glándula tiroidea, con realce heterogéneo y algunos linfonodos peritiroideos. Esqueleto torácico sin lesiones de carácter destructivo.

IMPRESIÓN DIAGNÓSTICA:
Atelectasia lobar inferior derecha, con signos de obstrucción bronquial por secreciones. Bocio nodular.